Informe de TC de tórax
Descripción de hallazgos: Árbol traqueo-bronquial principal permeable. Se identifican múltiples focos de condensación y algunos focos en vidrio esmerilado, de distribución predominantemente periférica y algunos con morfología redondeada, que comprometen todos los lóbulos pulmonares, de predominio hacia las bases. Superficies pleurales y pericardio sin alteraciones. Corazón de tamaño normal. Grandes vasos mediastínicos de trayecto y calibre normal. Ateromatosis libres aórtica y coronaria. No se identifican linfonodos mayores de 10 mm. No se observan lesiones óseas de aspecto agresivo.
Impresión diagnóstica: Neumonía multifocal con patrón sugerente de COVID-19. Ateromatosis aórtica y coronaria.